Tomografía computada de tórax

Hallazgos:
Se obtuvo adecuada representación del territorio arterial pulmonar con la inyección de contraste endovenoso. El tronco de la arteria pulmonar se encuentra aumentado de tamaño, midiendo 32 mm., es permeable al igual que las ramas intra-pulmonares, lobares y segmentarias. No hay ramas ocluidas ni estenóticas. El ventrículo derecho se encuentra dilatado, con diámetro de 6 cm., y hay incurvación paradojal del septo interventricular, con relación ventrículo derecho-ventrículo izquierdo mayor a 1, levemente más evidente que en el estudio previo. Persisten adenopatías hiliares bilaterales. La tráquea y los bronquios principales se encuentran permeables, sin lesiones intraluminales, el compromiso pulmonar difuso no ha variado significativamente, persistiendo las áreas de aumento de la densidad en vidrio esmerilado, quistes pulmonares, panalización y bronquiectasias como fue descrito, en particular no se observa aparición de áreas de consolidación ni nuevas opacidades pulmonares.

Impresión:
Sin evidencias de trombo-embolismo pulmonar actual. Signos de hipertensión pulmonar y sobre carga del ventrículo derecho. Enfermedad pulmonar difusa con patrón tipo UIP. Adenopatías hiliares y mediastínicas posiblemente en este mismo contexto.